Tomografía computada de tórax
Descripción de hallazgos: Árbol traqueo-bronquial principal permeable. Pulmones adecuadamente insuflados, sin imágenes de condensación. Pequeños nódulos pulmonares periféricos en los lóbulos superiores, el mayor de 5 mm en el LSI (imagen 98) posiblemente en relación a cambios inflamatorios de la vía aérea pequeña. No se observa nódulos sospechosos. Leve engrosamiento pleural apical bilateral, mayor a derecha. No se observa derrame. Cisura accesoria en el lóbulo inferior derecho. Corazón de tamaño normal. Calcificación del anillo mitral. Vasos mediastínicos de trayecto y calibre normales. Aorta y vasos supraórticos con calcificaciones parietales. No se observa linfonodos aumentados de tamaño. Esqueleto torácico sin lesiones traumáticas ni infiltrativas evidentes.
Impresión diagnóstica: Ateromatosis aórtica y de vasos supraórticos.